Hallazgos:
Árbol tráqueo-bronquial principal permeable. Lobectom÷ia superior derecha. Traqueocele posterior derecho, sin variaciones respecto a examen previo. Grandes vasos mediastínicos de trayecto y calibre normal. La aorta ascendente mide 29 mm, la aorta descendente mide 23 mm. El tronco de la arteria pulmonar mide 18 mm.. En el parénquima pulmonar no se observan condensaciones. Imágenes de aspecto cicatricial con retracción pleural en vértice del pulmón derecho. Nódulo de 1 cm de diámetro mayor en vértice pulmonar en relación a imagen cicatricial mencionada, de menor tamaño que en control previo. No se observa derrame pleural. No se observa linfonodos mediastínicos aumentados de tamaño. Corazón de tamaño normal. El examen en ventana ósea muestra cambios degenerativos multisegmentarios, sin evidencias de lesion secundaria. En los cortes visibles abdominales se observa aerobilia y tres quistes hepaticos en el segmento VIII de 12, 8 y 6 mm respectivamente y un quiste simple en segmento III de 11 mm de diámetro mayor. Presencia de shunt gastro esplenicos.

Impresión diagnóstica:
Examen sin evidencias de diseminación torácica de patología de base. Cambios cicatriciales de lobectomía derecha. Nódulo apical derecho sin cambios respecto a examen previo. Quistes simples hepáticos.